TC de tórax

Hallazgos:
Tráquea y bronquios principales permeables. No han aparecido nódulos pulmonares sospechosos ni condensaciones. Nódulos calcificados en segmento medial del lóbulo medio, benignos Superficies pleurales sin alteraciones. Corazón de tamaño normal. Pericardio fino, sin derrame. Grandes vasos mediastínicos permeables, de trayecto y calibre normal. No se observan linfonodos mediastínicos ni axilares mayores de 10 mm. Esqueleto torácico sin lesiones traumáticas ni destructivas. Reservorio de quimioterapia pectoral derecho con extremo en vena cava superior.

Impresión:
Sin evidencia de diseminación torácica.